Informe de TC de tórax
Hallazgos: Vía aérea y bronquios principales permebales. Traqueocele derecho. Engrosamiento pleural y subpleural irregular bilateral, de predominio en lóbulos superiores, asociado a áreas de retículo y engrosamiento septal interlobular escaso. Algunas bronquiectasias por tracción periférica asociado al engrosamiento descrito. Bronquiectasias y bronquiolectasias por tracción de distribución parcheada, de leve mayor cuantía en segmentos superiores de ambos lóbulos inferiores, con respeto de los ángulos costodiafragmáticos. Comparar con estudio previo no se observan cambios. No han aparecido focos de condensación, micronódulos o panalización. No se observa condensación ni derrame pleural. Pericardio sin alteraciones. Corazón de tamaño normal. Calcificaciones coronarias. Grandes vasos mediastínicos de calibre y trayecto normales. No se observa linfonodos mediastínicos mayores de 10 mm. Esqueleto torácico sin lesiones infiltrativas ni traumáticas.
Impresión: Enfermedad pulmonar intersticial con elementos de fibrosis de predominio superior, sin cambios significativos al comparar con estudio anterior. Su distribución y características plantean el diagnóstico de una fibroelastosis pleuropulmonar. Ateromatosis coronaria.